Descripción de hallazgos:
Corazón y vasos del mediastino de calibre y trayecto normal. Leve ateromatosis aórtica. No hay adenopatías mediastínicas, como variante hay un lóbulo de la vena acigos, hallazgo sin significado patológico. Vía aérea central permeable. Pulmones adecuadamente insuflados, sin imágenes de consolidación, nódulos o masas pulmonares. Reservorio para quimioterapia en pared torácica superior izquierda con extremo distal de catéter a nivel de tronco venoso izquierdo que se ve permeable.

Impresión diagnóstica:
Sin evidencias de diseminación torácica ni cambios significativos respecto a estudio previo.